TC de tórax

Hallazgos:
Vía aérea traqueo bronquial principal permeable, con algunas calcificaciones de cartílagos traqueales. Engrosamiento bronquial bilateral, mayor en el lóbulo inferior derecho. Disminución de volumen y bandas parenquimatosas en el lóbulo medio. Atelectasia basales subdiafragmáticas. Enfisema centrolobulillar y paraseptal, con leve dilatación bronquial basal derecho. Nódulo de 5 mm en el LSI (imagen 37). En lóbulo medio, nódulos calcificados de 4 y 5 mm. Superficies pleurales y pericárdicas sin alteraciones. Corazón de tamaño normal. Calcificaciones en la pared de la aorta. Dilatación sacular en la región proximal del cayado, de hasta 50 mm de diámetro. Dilataciónes saculares y fusiformes en aorta descendente de hasta 38 mm. El tronco de la arteria pulmonar mide 32 mm, la aorta ascendente mide 38 mm. Aterosclerosis coronaria. Linfonodos mediastínicos de tamaño normal. Hernias diafragmáticas posterior derecha con contenido adiposo. La opacidad de la radiografía corresponde a una hernia posterolateral, también con contenido adiposo. Esqueletos torácicos sin alteraciones destructivas.

Impresión:
Enfisema pulmonar. Aneurismas de aorta torácica según lo descrito, de mayor tamaño en el cayado. Pequeño nódulo pulmonar izquierdo de naturaleza indeterminada. Hernia diafragmáticas posteriores.